TC de tórax
Hallazgos: Vía aérea central principal permeable. No se identifican focos de condensación. Pequeños nódulos pulmonares bilaterales, con patrón de calcificación benigno, mayores a derecha. Engrosamiento liso de los septos, más evidente hacia la periferia de las regiones posteriores y algunas tenues opacidades en vidrio esmerilado bilaterales peribroncovasculares de predominio central y otras subpleurales. Corazón de tamaño normal. Leve derrame pericárdico. No se observa derrame pleural. Tronco de la arteria pulmonar de calibre normal, mide 28 mm. Aorta torácica de calibre normal con finas placas cálcicas en arco y aorta descendente. Vasos supraaórticos permeables, con calcificaciones en arterias subclavias. Venas yugulares, subclavias, innominada y vena cava superior permeables, no identificando trombos. Linfonodos mediastínicos menores de 10 mm. Leves cambios de aspecto edematoso del celular subcutáneo de la pared torácica anterior. Algunas calcificaciones glandulares mamarias. Lóbulo tiroideo derecho aumentado de tamaño con extensión al mediastino y nódulos en su espesor, con uno de mayor tamaño de 18 mm.
Impresión: Engrosamiento septal y opacidades en vidrio esmerilado bilaterales, que pueden ser origen congestivo. Por su distribución parece poco probable un origen inflamatorio infeccioso, aunque no posible descartar. Leve derrame pericárdico. Leve ateromatosis aórtica y de vasos supraaórticos. Cambios edematosos de la pared torácica anterior. Bocio multinodular con extensión intratorácica.